Informe de TC de tórax
Hallazgos: Masa mediastínica anterior de aproximadamente 8.1 x 11.8 x 6.5 cms en sus diámetros anteroposterior, transverso y longitudinal respectivamente, de bordes bien definidos, con atenuación de partes blandas, heterogénea, con algunas áreas de atenuación líquida, que en su porción supero-anterior presenta clips metálicos. La masa contacta los principales vasos mediastínicos. Atelectasia casi total del lóbulo superior derecho. No se observan nódulos parenquimatosos pulmonares ni imágenes de condensación. Linfonodos mediastínicos y paracardiacos derechos aumentados de tamaño, hasta 13 mm. Adenopatías supraclaviculares izquierdas, y de ambas cadenas yugulares inferiores en las imágenes disponibles del cuello. Tráquea permeable. Amputación por compresión extrínseca del bronquio para el lóbulo superior derecho. Leve derrame pleural derecho, leve derrame pericárdico. Corazón de tamaño normal. Reservorio de quimioterapia ubicado en las partes blandas pectorales izquierdas con catéter ubicado en vena cava superior. Esqueleto torácico sin lesiones traumáticas ni infiltrativas evidentes.
Impresión diagnóstica: Masa mediastínica anterior asociada a adenopatías mediastínicas , supraclaviculares y cervicales inferiores, compatible con diagnóstico de referencia. Atelectasia del Lóbulo superior derecho. Leves derrames pleural derecho, y pericárdico.